Descripción de hallazgos:
Árbol traqueo-bronquial principal permeable con tubo traqueal con extremo distal a 40 mm de la carina. Moderado derrame pleural bilateral, mayor a izquierda. Catéter multipropósito con extremo distal en la región posterobasal del espacio pleural derecho. Atelectasia total de los lóbulos inferiores. Las áreas con densidad líquida en el parénquima atelectásico impresionan corresponder a zonas de extensión del derrame pleural. Pequeño nódulo calcificado subpleural de 3 mm en el lóbulo medio (Imagen 188), sin significado patológico. Imágenes lineales pulmonares subpleurales a derecha. Dos placas pleurales calcificadas derechas. Corazón de tamaño normal. Grandes vasos mediastínicos de trayecto y calibre normales. No se observa linfonodos mediastínicos aumentados de tamaño. Esqueleto torácico sin lesiones infiltrativas. Secuelas de fracturas costales anteriores derechas. Catéter venoso yugular derecho con extremo distal en vena cava superior. Catéter venoso subclavio izquierdo con extremo distal en vena cava superior. Sonda enteral con extremo distal en estómago.

Impresión:
Atelectasia completa de lóbulos inferiores. Moderado derrame pleural bilateral, mayor a izquierda. Placas pleurales calcificadas derechas.